Tomografía computada de tórax

Hallazgos:
Árbol tráqueo-bronquial principal permeable. Nódulo de 3 mm redondeado de bordes bien definidos en segmento laterall del lóbulo inferior izquierdo (imagen 81). Opacidad ovalada en cisura mayor izquierda de 3 mm en su diámetro menor, que pudiese corresponder a un linfonodo cisural (imagen 64). Respecto a estudio previo los nódulos han disminuido en número y tamaño. No se observan nuevos nódulos pulmonares. Atelectasia subsegmentarias del lóbulo medio y língula. Linfonodos mediastínicos hiliares subcarinales paraaórticos y paratraqueales menores a 10 mm. Han disminuido de tamaño respecto al estudio previo. Superficies pleurales y pericardio sin alteraciones. Corazón de tamaño normal. Grandes vasos mediastínicos de trayecto y calibre normales. Calcificaciones parietales de aorta ascendente, aorta descendente y arco aórtico. Esqueleto torácico evaluable sin lesiones óseas traumáticas ni infiltrativas evidentes. Espondilosis dorsal. Clips quirúrgicos de colecistectomía.

Impresión:
Pequeños nódulos pulmonares, que de acuerdo antecedente corresponde a manifestación de sarcoidosis, en menor número y tamaño respecto a estudio previo. También han disminuido de tamaño las adenopatías mediastínicas. Ateromatosis aórtica. Espondilosis de columna dorsal